TC de tórax
Descripción de hallazgos: Examen limitado por artefactos de movimiento lo que impide una adecuada visualización de ramas subsegmentarias. Se obtiene una adecuada opacificación de la arteria pulmonar y sus ramas, no se observan imágenes endoluminales sugerentes de trombos. Tronco de arteria pulmonar de calibre normal (2,4 cms) Árbol tráqueo-bronquial principal permeable. Tubo endotraqueal bien posicionado. Grandes vasos mediastínicos de trayecto y calibre normal, placas de ateroma calcificadas parietales en aorta torácica desde su origen. Enfisema centrolubillar distribuido principalmente en lóbulos superiores, medio y língula. Focos de condensación en ambas bases pulmonares asociado a leve a moderado derrame pleural bilateral. No se observa linfonodos mediastínicos aumentados de tamaño. Corazón de tamaño normal. Se observa leve derrame pericárdico. Sonda enteral con extremo distal ubicado en estómago.
Impresión: Examen negativo para TEP. Focos e condensación de segmentos basales de ambos lóbulos pulmonares inferiores asociado a leve a moderado derrame pleural bilateral. Leve derrame peicárdico. Enfermedad ateromatosa cálcica de aorta.